Hallazgos:
Tráquea y bronquios principales de calibre conservado y permeables. Arco aórtico y vasos supraaórticos de calibre conservado y permeables con algunas placas de ateromatosis cálcica no oclusivas. Tronco de la arteria pulmonar de calibre normal. Defecto de llene de la arteria pulmonar para el segmento medial y basal posterior del lóbulo inferior derecho. Relación VD/VI menor a 1. Corazón de tamaño normal. No se observa derrame pericárdico. No se observan adenopatías mediastínicas. Parénquima pulmonar de adecuada transparencia. No se observan nódulos ni condensaciones. Engrosamiento parietal asimetrico del tercio distal del esófago de 44 x 53 mm de diámetro transverso y longitudinal respectivamente, con leve dilatación del esófago proximal asociado a adenopatIa paraesofagica de 9 mm de diámetro menor. Adenopatía gastroesofágica de 21 mm de diámetro mayor. No se observa derrame pleural ni neumotórax.

Impresión:
Hallazgos compatibles con tromboembolismo pulmonar de ramas segmentarias basales derechas. Engrosamiento parietal de aspecto neoplásico del esófago distal asociado a adenopatías regionales.